Tomografía computada de tórax

Hallazgos:
Árbol tráqueo-bronquial principal permeable. Grandes vasos mediastínicos de trayecto y calibre normal. Abundantes placas calcificadas en las paredes aorticas. Bandas atelectasicas basales bilaterales. Nódulo de 2.8 mm en el segmento posterior del LSD. Nódulo de 1.7 mm en el segmento superior del LII. No se observa derrame pleural. No se observa linfonodos mediastínicos aumentados de tamaño. Corazón de tamaño normal. Calcificaciones en arterias coronarias. Clips quirúrgicos en unión de esófago distal y remanente gástrico. Imagen sugerente de fundoplicatura y hernia hiatal.

Impresión:
Nódulos pulmonares de aspecto inespecifico. Ateromatosis calcica aortica y coronaria.